Informe de TC de tórax
Descripción de hallazgos: Tráquea y bronquios principales permeables. Numerosos nódulos pulmonares de distintos tamaños y distribución al azar, el nódulo de mayor tamaño corresponde a un nódulo sólido espiculado de 22 mm. del segmento superior del lóbulo inferior derecho que contacta la cisura. Derrame pleural derecho de leve cuantía, con un componente intracisural. Adenopatías mediastínicas paratraqueales superiores e inferiores aorto-pulmonares y subcarinales confluentes. Adenopatías cervicales inferiores y supraclaviculares bilaterales. Los cortes que incluye abdomen muestran adenopatías retroperitoneales. No hay derrame pericárdico. Adenopatías paracardíacas derechas de hasta 10 mm. Corazón de tamaño normal. En los cortes en ventana ósea se han advertidos algunos focos escleróticos de pequeño tamaño en cuerpos vertebrales dorsales.
Impresión: Los hallazgos descritos son compatibles con diseminación neoplásica pulmonar, nodal y ósea. Hay un nódulo pulmonar de mayor tamaño en el lóbulo inferior derecho ¿primario?. Leve derrame pleural derecho.